TOMOGRAFÍA COMPUTADA DE TÓRAX

DESCRIPCIÓN DE HALLAZGOS:
Árbol traqueo bronquial principal permeable. No se observan imágenes de condensación. Nódulo pulmonar basal posterior izquierdo de 5 mm (imagen 178). Superficies pleurales y pericardio sin alteraciones. No se observa derrame. Corazón de tamaño normal. Calcificaciones en el plano valvular aórtico. Grandes vasos mediastínicos de trayecto y calibre normal. Ateromatosis aorto coronaria. No se observan linfonodos mediastínicos aumentados de tamaño. Bocio multinodular con extensión a mediastino anterior, traspasando el límite del manubrio esternal en aproximadamente 23 mm. Impronta levemente la tráquea sin producir estenosis. No se observan lesiones óseas destructivas. Quiste renal izquierdo.

IMPRESIÓN DIAGNÓSTICA:
Bocio multinodular con extensión a mediastino anterior. Pequeño nódulo pulmonar basal izquierdo, de naturaleza indeterminada. Ateromatosis aorto coronaria.